TC DE TÓRAX
DESCRIPCIÓN DE HALLAZGOS: Traquea y bronquios permeables. Engrosamiento bronquial difuso bilateral en los lóbulos inferiores. Bandas atelectásicas en las regiones basales y pequeño foco de condensación basal posterior en el lóbulo inferior derecho. No se observan nódulos pulmonares. En la superficie pleural derecha se observan tres nódulos sólidos de 7, 11 y 14 mm El nódulo visible en la radiografía corresponde a un nódulo pleural fusiforme de 4 cm de diámetro, que capta contraste endovenoso. Se relaciona con el borde anterior de la 5ª costilla izquierda, la cual presenta una fractura a este nivel. En la región paravertebral izquierda a la altura del hiato aórtico se visualiza otro nódulo de 3.2 x 1.3 cm, de similares características. Grandes vasos de trayecto y calibre conservado. Aterosclerosis aortita y coronaria. Corazón de tamaño normal. Leve cantidad de líquido pericárdico. Linfonodos hiliares y mediastínicos de tamaño normal.
IMPRESIÓN: Signos inflamatorios bronquiales en los lóbulos inferiores y pequeño foco de condensación en el lóbulo inferior derecho. Nódulos pleurales bilaterales, de mayor tamaño a izquierda y nódulo paravertebral izquierdo, que dado los antecedentes pueden corresponder a plasmocitomas. Fractura costal izquierda. Ateroesclerosis aórtica y coronaria.